Tomografía computada de tórax
Descripción de hallazgos: Árbol traqueobronquial principal permeable. Enfisema pulmonar de predominio en lóbulos superiores, mayor a derecha, de predominio centro-lobulillar. Pequeñas opacidades lineales basal derecha y lingular sugerentes de fenómenos atelectásicos. En el segmento anterior del lóbulo superior derecho se observa un nódulo sólido de 3 mm (imagen 92). En el lóbulo medio y lóbulo inferior derecho se observa dos nodulos poligonales adosados a la cisura, con aspecto de linfonodos intrapulmonares (imagen 95-96) No se observan otros nódulos pulmonares mayores a 2 mm . Superficies pleurales y pericardio sin alteraciones. Corazón de tamaño normal. Calcificaciones en ramas de arterias coronarias. Grandes vasos mediastínicos de calibre y trayecto normal. Ateromas hipodensos y calcificados en el arco aórtico y aorta descendente. No se observan linfonodos mediastínicos aumentados de tamaño. El esqueleto óseo no presenta alteraciones destructivas.
Impresión: Pequeños nódulos pulmonares derechos de naturaleza indeterminada, algunos con aspecto de linfonodos intrapulmonares, Ateromatosis aortica y coronaria. Enfisema pulmonar.